TC de tórax
Hallazgos: Árbol traqueo-bronquial principal permeable. Pulmones adecuadamente insuflados, sin imágenes de condensación ni nódulos. Superficies pleurales y pericardio sin alteraciones. Corazón de tamaño normal. Grandes vasos mediastínicos de trayecto y calibre conservado. Reservorio de quimioterapia en región pectoral derecha, con catéter yugular derecho con su extremo en aurícula derecha. No se observan linfonodos mediastínicos ni hiliares aumentados de tamaño. Esqueleto torácico sin lesiones.
Impresión: Examen sin evidencias de diseminación neoplásica endotorácica.